TC DE TÓRAX

DESCRIPCIÓN DE HALLAZGOS:
Árbol traqueo bronquial principal permeable. Nódulos de 5.4 mm en el segmento apical del lóbulo superior derecho (2). Nódulos pulmonares bilaterales sin cambios significativos, No se observa derrame pleural. No hay signos de compromiso pulmonar intersticial. No se visualizan linfonodos aumentados de tamaño Aorta y arteria pulmonar son de calibre normal. Corazón de tamaño normal. No hay derrame pericárdico.

IMPRESIÓN:
Nódulos pulmonares bilaterales, sin cambios significativos respecto a examen previo.